INFORME DE TC DE TÓRAX

HALLAZGOS:
Artefacto por movimiento respiratorio, que degrada la calidad de imagen. Vía aérea principal permeable, con engrosamiento difuso de las paredes bronquiales. Secreciones en el lumen de la tráquea. No se observa focos de condensación. Atelectasias subsegmentarias bibasales. Densidades centrolobulillares y en vidrio esmerilado escasas en el segmento posterior del lóbulo superior derecho y, en menor medida, en el segmento superior del lóbulo inferior derecho. Micronódulos calcificados periféricos en el pulmón derecho. Leve enfisema pulmonar paraseptal. No se observa derrame pleural. Superficie pleural lisa. Grandes vasos mediastínicos permeables. Placas de ateroma parcialmente calcificadas parietales aórticas y en troncos supraaórticos. Corazón de tamaño conservado. Extensas calcificaciones en arterias coronarias. No se observa derrame pericárdico. No se observa adenopatías mediastínicas. Nódulos tiroideos bilaterales hipodensos. Hernia diafragmática, con ascenso de fondo y cuerpo gástrico al tórax. Sonda enteral con extremo distal intratorácico en el esófago distal. Fractura no desplazada de aspecto reciente del tercer arco costal izquierdo y fracturas de aspecto antiguo de arcos costales inferiores izquierdos.

IMPRESIÓN DIAGNÓSTICA:
Leve vidrio esmerilado pulmonar derecho, que puede ser de origen inflamatorio. Calcificaciones dendritiformes en el pulmón derecho. Ateromatosis aortocoronaria. Hernia hiatal. Leve enfisema pulmonar. Pequeños nódulos tiroideos. Fractura costal izquierda de aspecto reciente.